Hallazgos: Árbol tráqueo-bronquial principal permeable. Grandes vasos mediastínicos de trayecto normal. No presentan engrosamientos parietales. Se observa prominencia de la arteria pulmonar y sus ramas principales, lo que podria estar en el contexto de hipertension pulmonar. Pulmones bien insuflados. Presentan multiples areas parcheadas en vidrio esmerilado Derrame pleural derecho. Superficie pleural izquierda sin alteraciones. No se observa linfonodos mediastínicos aumentados de tamaño. Corazón de tamaño normal. Nodulo tiroideo heterogeneo de 2.3 cm en lóbulo izquierdo. Protesis mamaria izquierda.
Impresión diagnóstica: Las alteraciones descritas a nivel del parénquima pulmonar son inespecíficos, entre los diagnosticos diferenciales se puede mencionar neumonia multifocal, hemorragia alveolar. Nodulo tiroideo izquierdo